Informe de TC de tórax

Hallazgos:
Árbol traqueobronquial principal permeable. Los nódulos pulmonares se aprecian de similar tamaño. El de mayor tamaño, en el segmento basal lateral del LII, mide de 4 mm (imagen 232). No se identifican nuevos nódulos. No se observa focos de condensación, derrame pleural ni neumotórax. Corazón de tamaño normal. Sin derrame pericárdico. Arteria subclavia derecha aberrante, como variante anatómica. No se observa linfonodos mediastínicos aumentados de tamaño. Esqueleto torácico sin lesiones óseas traumáticas ni infiltrativas.

Impresión:
Seguimiento de seminoma tratado sin signos de diseminación. Nódulos pulmonares bilaterales sin cambios significativos.